Tomografía computada de tórax

Descripción de hallazgos:
Examen limitado por artefacto de movimiento. Se logra adecuado contraste a nivel de arteria pulmonar y ramas segmentarias. No se observan defectos de llene sugerentes de trombos. Arteria pulmonar a nivel de la bifurcación de calibre normal. Cámaras cardiacas de tamaño normal, sin desviación de septo y con relación VD/VI menor a 1. Grandes vasos mediastínicos de trayecto y calibre normal. Pulmones hipoinsuflados. Importante ascenso del hemidiafragma izquierdo conteniendo estómago, bazo, ángulo esplénico del colon y cola del páncreas, con atelectasia pasiva de gran parte del lóbulo inferior y del lóbulo superior izquierdos y que genera gran desviación del mediastino hacia contralateral. Bandas atelectásicas basales derecha y en lóbulo medio. No se observan nódulos sospechosos ni masas pulmonares. Desviación del mediastino al lado derecho secundario a la parálisis diafragmática descrita. No se observa derrame pleural. No se observa linfonodos mediastínicos aumentados de tamaño.

Impresión diagnóstica:
Examen negativo para tromboembolismo pulmonar. Ascenso del hemidiafragma izquierdo con desviación del mediastino hacia derecha asociado a atelectasia pasiva de gran parte de lóbulos superior e inferior izquierdos. Bandas atelectásicas basales derecha y en lóbulo medio.